TOMOGRAFÍA COMPUTADA DE TÓRAX
HALLAZGOS: Árbol traqueo bronquial principal permeable. En el segmento apical del lóbulo superior derecho, persiste, sin cambios la opacidad nodular, la cual presenta broncograma aéreo y mide hasta 15 mm (imagen 45). Persisten algunas opacidades nodulares centrolobulillares mal definidas en todos los segmentos pulmonares, predominando en el segmento anterior del lóbulo superior derecho. No se observa derrame pleural. Corazón de tamaño normal. Pericardio sin alteraciones. Grandes vasos mediastínicos de trayecto y calibre conservado. Calcificaciones parietales aórticas. No se observa linfonodos mediastínicos mayores a 10 mm. Esqueleto óseo torácico sin evidencias de lesión traumática ni destructiva.
IMPRESIÓN DIAGNÓSTICA: Opacidad nodular pulmonar apical derecha sin cambios, pudiera corresponder a lesión inflamatoria o neoplásica. Signos de bronquiolitis infecciosa bilateral.